DESCRIPCIÓN DE HALLAZGOS:
Examen técnicamente adecuado, con buena opacificación de la arteria pulmonar y sus ramas. No se observan defectos de llene en el árbol arterial pulmonar compatibles con trombos. Tronco de la arteria pulmonar de 26 mm de diámetro. Cámaras cardiacas de tamaño conservado, con relación VD/VI < 1. Grandes vasos mediastínicos sin alteraciones. No se observan linfonodos mediastínicos aumentados de tamaño. Superficies pleurales y pericardio sin alteraciones. Árbol traqueo-bronquial principal permeable. Múltiples áreas de atenuación en vidrio esmerilado, de distribución periférica y peribroncovascular, bilaterales, difusas, algunas de ellas condensantes hacia las bases. Atelectasias subsegmentarias de ambos lóbulos inferiores. No se identifican nódulos sospechosos. Esqueleto torácico sin lesiones de aspecto agresivo.

IMPRESIÓN:
Examen sin evidencias de tromboembolismo pulmonar. Focos de vidrio esmerilado bilaterales sospechosos de neumonía por COVID-19. El diagnóstico diferencial incluye otras neumonías virales.